INFORME DE TC DE TÓRAX

DESCRIPCIÓN DE HALLAZGOS:
Árbol traqueo-bronquial principal permeable. Pulmones adecuadamente insuflados, sin imágenes de condensación. Nódulo poligonal derechos adyacente a las cisuras, con aspecto de linfonodo. Atelectasias bibasales, segmento apical del lóbulo inferior izquierdo y la língula. Superficies pleurales y pericardio sin alteraciones. Corazón de tamaño normal. Grandes vasos mediastínicos de trayecto y calibre normales. Linfonodo paratraqueal derecho levemente aumentado de tamaño, mide 12 mm. Esqueleto torácico sin lesiones traumáticas ni infiltrativas evidentes. Reservorio de quimioterapia en hemitórax izquierdo parcialmente visualizado en su trayecto, con extremo distal en vena cava superior. Catéter venoso subclavio derecho con extremo distal en vena cava superior.

IMPRESIÓN:
Atelectasias bibasales y subsegmentarias izquierdas.